Informe de TC de tórax

Descripción de hallazgos:
Árbol traqueo-bronquial principal permeable. Nódulos pulmonares bilaterales de distribución al azar, algunos han aumentado su tamaño respecto a estudio previo. El de mayor tamaño se ubica en el segmento ápico-posterior del LSI, actualmente mide 14 mm (imagen 120), otro nódulo de 6 mm (imagen 121), 6 mm en segmento anterior de LSI (imagen 126). No han aparecido nuevos nódulos. No se observa focos de condensación, ni derrame pleural. Superficies pleurales y pericardio sin alteraciones. Corazón de tamaño normal. Grandes vasos mediastínicos de trayecto y calibre normales. No se observa linfonodos mediastínicos aumentados de tamaño. Esqueleto torácico sin lesiones traumáticas ni infiltrativas evidentes. Reservorio subcutáneo pectoral derecho con catéter con extremo distal insinuado en aurícula derecha.

Impresión diagnóstica:
Nódulos pulmonares bilaterales, el del lóbulo superior izquierdo de mayor tamaño respecto a estudio previo.